Tomografía computada de tórax

Hallazgos:
En el pulmón derecho se observan bronquiectasias en los tres lóbulos, centrales, la mayor de ellas ubicada en el segmento medial del lóbulo medio. La mayoría de estas bronquiectasias son cilíndricas y algunas con morfología arrosariada. Lobectomía inferior izquierda. En el pulmón izquierdo se observan también bronquiectasias, cilíndricas en la región superior y varicosas en la región inferior, en este último segmento asociado a impactación mucosa de la vía aérea distal y aglutinación de estructuras broncovasculares en la región central. Destaca una bronquiectasia quística de 6 mm. de diámetro en la región inferior. No se observan focos de condensación ni nódulos. Superficies pleurales normales. Mediastino desviado a izquierda. Grandes vasos de configuración y calibre conservado. Corazón de tamaño normal. No se observan linfonodos hiliares o mediastínicos aumentados de tamaño. Tiroides sin alteración.

Impresión:
Bronquiectasias bilaterales cilíndricas y varicosas, mayores en el pulmón izquierdo.